Informe de TC de tórax
Hallazgos: Arteria pulmonar de calibre y trayecto conservado. Aorta y vasos supraaórticos de trayecto y calibre conservado. No observo linfonodos mediastínicos aumentados de tamaño. Tráquea y bronquios principales permeables. En el mediastino anterior se observa remanente tímico, sin cambios respecto a examen previo. Pequeño nódulo de 4 mm. en el segmento apical del lobulo superior derecho, sin cambios. Pequeñas imágenes lineales de aspecto residual en segmento posterior del lóbulo superior derecho. Cavidades cardíacas de características habituales.
Impresión: Pequeño nódulo pulmonar, estable en tamaño.